TC de tórax

Descripción de hallazgos:
Árbol tráqueo-bronquial principal permeable. Grandes vasos mediastínicos de trayecto y calibre normal. Pulmones bien insuflados, sin imágenes de condensación. Pequeños nódulos calcificados bilaterales menores de 3 mm. Persiste sin cambios nódulo en segmento superior del lóbulo inferior derecho, mide 4 mm. No se observa derrame pleural ni pericárdico. No se observa linfonodos mediastínicos aumentados de tamaño. Corazón de tamaño normal.

Impresión:
Pequeños nódulos calcificados bilaterales. Nódulo derecho, de naturaleza indeterminada, sin cambios respecto a estudio previo.